Tomografía computada de tórax

Antecedentes:
Síndrome consuntivo. Baja de peso. HD.

Hallazgos:
Vía aérea permeable de calibre conservado. Derrame pleural bilateral leve, sin signos de loculación. Atelectasia pasiva del parénquima pulmonar adyacente. No se observan focos de condensación o nódulos mayores de 5 mm. Aorta de trayecto y calibre conservado. Placas de ateroma en la pared aórtica y en arterias coronarias. Arteria pulmonar de calibre conservado. Corazón aumentado de tamaño, principalmente la aurícula izquierda. Gruesas calcificaciones en el anillo mitral. Calcificaciones y engrosamiento de la válvula aórtica. Linfonodos hiliares y mediastínicos de tamaño normal. Esófago de grosor conservado. Cambios degenerativos de columna dorsal.

Impresión:
Leve derrame pleural bilateral. Aterosclerosis aórtica y coronaria. Valvulopatía aórtica y posiblemente mitral.